Informe de TC de tórax

Descripción de hallazgos:
Extensa imagen de condensación y atelectasia de aspecto neoplásico en el lóbulo superior derecho que se extiende hacia la región hiliar y el mediastino. El bronquio fuente derecho se observa rodeado por imagen de partes blandas, de aspecto neoplásico y estenótico. Los bronquios para el lóbulo superior derecho están obliterados. La lesión se extiende hacia la pared torácica alcanzando el plano muscular. La lesión descrita se extiende hacia el mediastino contactando ampliamente la superficie pleural, invadiendo la vena cava superior. La imagen de partes blandas descrita alcanza hasta la región de la carina y compromete también la pared del esófago. Adenopatías mediastínicas, la mayor de ellas prevascular de 2.6 cm. Adenopatías hiliares derechas. Leve derrame pleural derecho. En el resto del parénquima pulmonar se observa moderado enfisema de predominio centro-lobulillar, mayor en los lóbulos superiores. Grandes vasos arteriales de trayecto y calibre conservado. Placa de ateroma calcificada en la pared aórtica y en arterias coronarias. Corazón de tamaño normal. Leve cantidad de líquido pericárdico. Nódulo de 2.8 cm adyacente al ventrículo izquierdo. Masa suprarrenal derecha de 4.5 cm de aspecto metastásico con invasión del parénquima hepático adyacente. Engrosamiento nodular de la glándula suprarrenal izquierda. No se identifican lesiones óseas destructivas. Nódulo mamario en el cuadrante ínfero interno de 17 mm, profundo. Nódulo subcutáneo en el hipocondrio derecho de 8 mm. Glándula tiroides aumentada de tamaño y con nódulos de 17 y 13 mm.

Impresión:
Extensa ocupación del lóbulo superior derecho de aspecto neoplásico con signos de invasión del mediastino. Leve derrame pleural derecho. Adenopatías mediastínicas e hiliares derechas. Masa suprarrenal derecha, engrosamiento nodular en la glándula suprarrenal izquierda y lesión focal hepática de aspecto metastásico. Nódulo mamario izquierdo.